Informe de TC de tórax
Antecedentes: Neoplasia gástrica. Control. Se compara con estudios previos.
Hallazgos: Tráquea con morfología en vaina de sable. Enfisema pulmonar de predominio centrolobulillar sin cambios. No se observan focos de condensación o nódulos mayores de 4 mm. Granuloma calcificado basal izquierdo. Persiste un leve reticulado subpleural basal de predominio derecho sin cambios significativos. No se han agregado hallazgos de fibrosis. Superficies pleurales normales. Grandes vasos del mediastino y corazón sin cambios. Vía venosa en vena cava superior. Placas de ateroma en la pared aórtica y en arterias coronarias. Algunas placas aórticas de contorno irregular. Linfonodos mediastínicos e hiliares de tamaño normal. Esófago sin lesiones. Estructura ósea sin lesiones destructivas o infiltrativas.
Impresión diagnóstica: Examen sin hallazgos sugerentes de diseminación en el tórax.